TOMOGRAFÍA COMPUTADA DE TÓRAX

HALLAZGOS:
Tráquea y bronquios fuentes permeables. Leve aumento del engrosamiento pleuroparenquimatoso en lóbulos superiores bilateral, de predominio apical, asociado a algunas bronquiolectasias por tracción, más evidente a nivel paramediastínico izquierdo y en el LM. Discreto aumento de los focos en vidrio esmerilado periféricos de los lóbulos superiores. Han aparecido mútiples pequeños nódulos de distribución centrolobulillar subpleurales en lóbulos superiores y segmentos superiores de lóbulos inferiores, asociados a engrosamiento septal irregular en los lóbulos superiores. No se identifica condensaciones, derrame pleural ni neumotórax. Corazón de tamaño normal. Sin derrame pericárdico. Pequeña calcificación en arteria coronaria izquierda. Grandes vasos mediastínicos de calibre y trayecto conservado. No observo linfonodos mediastínicos mayores de 10 mm. Esqueleto torácico sin lesiones agresivas evidentes. Nódulos tiroideos de similar tamaño. Hernia hiatal por deslizamiento.

IMPRESIÓN DIAGNÓSTICA:
Hallazgos descritos no sugerentes de neumonía por Covid 19. Pequeños nódulos centrolobulillares y reaparición de algunos focos de vidrio esmerilado en lóbulos superiores, que pudieran corresponder a reactivación de enfermedad previa (neumonía organizada vs neumonía eosinófila). Algunos cambios fibróticos pleuropulmonares en lóbulos superiores, de leve mayor cuantía. Hernia hiatal. Ateromatosis coronaria.